Informe de TC de tórax

Hallazgos:
Pequeña opacidad nodular de 5 mm en el segmento apical del lóbulo superior derecho. Nódulo de 3 mm en el segmento ápico posterior del lóbulo superior izquierdo. Nódulo de 3 mm en el segmento lingular inferior. No se observa signos de compromiso intersticial. Grandes vasos de configuración y calibre conservado. Corazón de tamaño normal. No se observan linfonodos hiliares o mediastínicos aumentados de tamaño. Lesión quística del ángulo cardiofrénico derecho que mide 4.5 x 3.3 cm compatible con un quiste pericárdico. No se observan lesiones óseas.

Impresión:
Pequeños nódulos pulmonares de aspecto tomográfico indeterminado, más probablemente benignos. Quiste pericárdico, como hallazgo incidental.